HALLAZGOS:
Vía aérea principal permeable. No se observa imagen de condensación. Tenues opacidades en vidrio esmerilado en la periferia del segmento lateral del lóbulo medio. Nodulos pulmonares de hasta 5 mm sin variaciones respecto de estudio previo. No se observa derrame pleural ni neumotórax. Grandes vasos mediastínicos de calibre y trayecto normales. No se observa linfonodos mediastinicos aumentados de tamaño

IMPRESIÓN:
Nódulos pulmonares bilaterales, estables en tamaño. Tenues opacidades en vidrio esmerilado periféricas en el lóbulo medio, inespecíficas.